TC DE TÓRAX

HALLAZGOS:
Árbol tráqueo-bronquial principal permeable. Grandes vasos mediastínicos de trayecto y calibre normal. Escasas placas de calcio en aorta y troncos supraaorticos. La aorta ascendente mide 31 mm, la descendente 22 y el tronco de la pulmonar 24 mm Pulmones bien insuflados, sin imágenes de condensación. Nódulo en relación a cisura mayor izquierda de 5 mm. No se observa derrame pleural. No se observa linfonodos mediastínicos aumentados de tamaño. Corazón de tamaño normal. En hígado se observan múltiples imágenes hipodensas de aspecto quístico algunas confluentes, la mayor de 8 cm.

IMPRESIÓN:
Aterosclerosis aórtica. Múltiples lesiones hepáticas de aspecto quístico